TC de tórax
Descripción de hallazgos: Árbol traqueo-bronquial principal permeable. No se observa imágenes de condensación. Múltiples nódulos pulmonares sólidos bilaterales de distribución aleatoria y predominio basal, que han aumentado de tamaño. A modo de ejemplo el nódulo pulmonar del segmento basal medial del lóbulo inferior derecho (imagen 167) que actualmente mide 18 mm y antes medía 15 mm. Existe acentuada captación de contraste endovenoso en las lesiones pulmonares descritas. Persisten pequeños nódulos en vidrio esmerilado de 5 mm en el segmento anterior del lóbulo superior derecho, sin variaciones significativas. Superficies pleurales y pericardio sin alteraciones. Corazón de tamaño normal. Grandes vasos mediastínicos de trayecto y calibre normales. No se observan linfonodos mediastínicos aumentados de tamaño. Esqueleto torácico sin lesiones traumáticas ni infiltrativas.
Impresión diagnóstica: Aumento de tamaño de los múltiples nódulos pulmonares bilaterales compatibles con implantes secundarios, hipervasculares.